INFORME DE TC DE TÓRAX

DESCRIPCIÓN DE HALLAZGOS:
Árbol traqueo bronquial principal permeable. Campos pulmonares adecuadamente expandidos. No se observan focos de condensación. Nódulos pulmonares en las siguientes ubicaciones: - Segmento superior del lóbulo inferior derecho: nódulo 3 mm. - Segmento superior del lóbulo inferior izquierdo: nódulo de 4 mm. y otro de 2 mm. No se observa derrame pleural ni neumotórax. No se observa linfonodos mediastínicos aumentados de tamaño. Cámaras cardíacas de tamaño conservado, sin derrame pericárdico. Aorta y grandes vasos de calibre conservado. Pequeña hernia hiatal por deslizamiento. Linfonodos axilares bilaterales hasta 11 mm.

IMPRESIÓN:
Nódulos pulmonares bilaterales de naturaleza indeterminada. Hernia hiatal.